TC de tórax
Hallazgos: Árbol traqueo-bronquial principal permeable. Pulmones hipoinsuflados. Engrosamiento septal bilateral asociado a algunas opacidades en vidrio esmerilado de predominio en segmentos basales posteriores. No se observan imágenes de condensación ni nódulos sospechoso mayores de 4 mm. Bandas atelectásicas bibasales. Superficies pleurales y pericardio sin alteraciones. Corazón aumentado de tamaño. Grandes vasos mediastínicos de trayecto y calibre conservados. Placas ateromatosas calcificaas en aorta, vasos supraaóticos y arterias coonarias. No se observan linfonodos mediastínicos aumentados de tamaño. Esqueleto torácico sin lesiones traumáticas ni infiltrativas evidentes.
Impresión: Signos de congestión pulmonar. Ateromatosis aortica, de vasos supraaórticos y arterias coronarias.